Informe de TC de tórax

Hallazgos:
Tráquea y vía aérea central permeable, moderada cantidad de secreciones ocupando parcialmente el lumen de la tráquea y bronquios principales. Se ha retirado el tubo traqueal. Persiste el foco de nodular de condensación con cavitacion central en el segmento anterior del lóbulo superior derecho, sin variación significativa. No observo nuevos focos de necrosis del parénquima. Persiste el componente difuso caracterizado por engrosamiento de septo interlobulillares y múltiples focos de consolidación parcheados en ambos campos, sin variación significativa. Derrame pleural bilateral, de leve cuantía, a izquierda y moderado a derecha, sin variación. Adenopatias en hilio pulmonar bilateral y subcarinales, sin variación. Derrame pericárdico de leve cuantía, menor que en estudio previo. Silueta cardiaca. Corazón de tamaño normal, aunque con leve dilatación del ventrículo izquierdo. Calcificaciones coronarias descendente anterior y circunfleja. Sonda enteral por esófago torácico con extremo distal dirigido al abdomen. Vía venosa central subclavia derecha con extremo distal en vena cava superior. Compromiso esquelético difuso, con lesiones líticas y escleróticas en esqueleto visible.

Impresión:
Control de neumonia necrotizante en lóbulo superior derecho, que no ha variado significativamente, tampoco ha variado el compromiso pulmonar difuso. Derrame pleural bilateral y derrame pericárdico en disminución. Alteración esquelética difusa, de aspecto neoplasico.